Tomografía computada de tórax

Descripción de hallazgos:
Tráquea y bronquios principales permeables. Pulmones poco insuflados. atelectasia pasiva parcial de los segmentos basales de ambos lóbulos inferiores. Pequeñas opacidades centrolobulillares agrupadas en ambos campos pulmonares, concordante con focos de bronquiolitis. Corazón aumentado de tamaño. Prótesis valvular aórtica. Calcificación parcial del anillo valvular mitral. Calcificación severa de los vasos coronarios, arco aórtico y aorta descendente torácica. Aumento difuso de la densidad del tejido adiposo, esta condiciones no se reconoce adenopatías mediastínicas. Derrame pleural bilateral de leve cuantía, sin evidencia de encapsulamiento en este estudio no contrastado. No observo derrame pericárdico significativo. La imagen de abdomen superior muestra cálculo en la vesícula, calcificado, ausencia de riñón izquierdo, y presencia de ascitis leve. Botón de gastrostomía bien posicionado.

Impresión:
Focos de bronquiolitis exudativa en ambos campos pulmonares. Derrame pleural de leve cuantía, atelectasia pasiva bibasal. Ateromatosis cálcica aórtica y coronaria.